Descripción de hallazgos: Árbol tráqueo-bronquial principal permeable, con tubo endotraqueal en posición adecuada. Pulmones regularmente insuflados, con focos de condensación bibasales asociado a derrame pleural bilateral de moderada cuantía con algunas burbujas. Neumotórax laminar izquierdo localizado en aspecto anterior. Densas bandas pulmonares apicales izquierdas. No se observa linfonodos mediastínicos aumentados de tamaño. Corazón de tamaño normal. Grandes vasos mediastínicos de trayecto y calibre normal. Calcificaciones parietales aórticas. Catéter venoso central izquierdo con extremo distal en vena cava superior. Catéter Swan-Ganz con extremo distal en arteria para el segmento lateral del lóbulo medio (se avisa a tratante) Sonda enteral avanzada al abdomen. Enfisema subcutáneo en la pared torácica izquierda. Cambios degenerativos de la columna dorsal.
Impresión diagnóstica: Control de neumotórax izquierdo, con lámina residual anterior. Focos de condensación bibasales con derrame pleural de moderada cuantía.